Hallazgos: Traquea y bronquios principales permeables y de calibre normal. En el parénquima se observa signo de una enfermedad pulmonar intersticial caracterizada por opacidades lineales irregulares, de predominio cortical asociado a aumento en vidrio esmerilado y bronquiectasias por tracción, hallazgo que son más destacados en las bases pulmonares. A este patrón se agrega extensas opacidades en vidrio esmerilado de distribución preferentemente central y engrosamiento de septos interlobulillares, esto último más evidente en la mitad superior de ambos pulmones. Las paredes bronquiales impresionan de grosor normal. Grandes vasos de configuración normal. Ateromatosis aórtica, de troncos supraórticos y coronaria. Corazón aumentado de tamaño. No se observa linfonodos hiliares o mediastínicos aumentados de tamaño. Glándulas suprarrenales normales. Quiste hepático.
Impresión: Signos de enfermedad pulmonar intersticial con fibrosis. Las extensas opacidades en vidrio esmerilado visibles pueden corresponder a edema pulmonar o exacerbación de su enfermedad intersticial. También podría mencionarse una infección por germen oportunista en caso de existir inmunosupresión. Cardiomegalia. Ateromatosis aórtica y de arterias coronarias.